Hallazgos: Tubo endotraqueal a 6 mm de la carina, en posición baja. Ya no se observan las secreciones del bronquio fuente izquierdo. Pequeño foco de relleno alveolar en segmento superior del lóbulo inferior derecho. Menor componente atelectásico del lóbulo inferior derecho y de los segmentos basales del lóbulo inferior izquierdo, actualmente con compromiso subsegmentario. Derrame pleural derecho laminar, de menor cuantía. No se observa derrame pleural izquierdo. Pericardio sin alteraciones. Corazón de tamaño conservado. Calcificaciones en el plano valvular aórtico. No se identifican linfonodos mediastínicos mayores de 10 mm. Grandes vasos mediastínicos de trayecto y calibre normales. Placas ateromatosas calcificadas en el arco aórtico, tronco braquiocefálico derecho y en arterias subclavias. Catéteres venosos derechos (2) e izquierdo, con extremos distales en vena cava superior. Sonda enteral con extremo distal avanzado al abdomen.
Impresión: Pequeño foco de relleno alveolar en segmento superior del lóbulo inferior derecho. Disminución del componente atelectásico de ambos lóbulos inferiores. Derrame pleural derecho laminar, de menor cuantía y resolución del derrame pleural izquierdo. Resto del estudio sin cambios.